Informe de TC de tórax
Hallazgos: Árbol tráqueo-bronquial principal permeable. Aorta elongada con calcificaciones parietales en arco aortico y aorta descendente. Aorta ascendente alcanza 40 mm de diámetro mayor. Pequeñas calcificaciones en válvula aórtica. Pulmones bien insuflados. Bronquiectasia por tracción en segmento anterior del lóbulo superior derecho con opacidad en porción distal, que posee densidad cálcica, con aspecto residual, que mide 14 mm x 10 mm. asociado a ganglio hiliar calcificado ispilateral. Escasas imágenes de enfisema centrolobulillar. No se observa derrame pleural. No se observa linfonodos mediastínicos aumentados de tamaño. Corazón de tamaño normal. Osteofitos en columna dorsal. Hernia de Bochladek pequeña derecha. Asimetría en densidad mamaria, mayor a derecha, que se sugiere estudiar con imágenes complemetarias.
Impresión diagnóstica: Alteración de la via aérea difusa con leve engrosamiento parietal y algunos signos de impactación mucosa. Nódulo de aspecto benigno lóbulo superior derecho. Enfisema centrolobulillar leve. Asimetría mamaria derecha que se sugiere caracterizar con estudios complementarios.